TC de tórax

Antecedentes clínicos:
Observación neumonía covid 19.

Hallazgos:
Vía aérea central principal permeable. Opacidades en vidrio esmerilado y focos de condensación pulmonar bilateral de distribución peribroncovascular y también hacia la periferia de ambos campos pulmonares. Las imágenes de condensación de mayor tamaño se ubican hacía el aspecto posterior del lóbulo superior izquierdo y de ambos lóbulos inferiores. No se aprecian nódulos pulmonares de aspecto sospechoso. No se observa derrame pleural ni pericárdico. Corazón de tamaño normal. Grandes vasos mediastínicos de calibre y trayecto conservados. Linfonodos en mediastino menores de 10 mm. Esqueleto torácico sin lesiones agresivas evidentes. Cambios degenerativos en columna dorsal.

Impresión:
Hallazgos sospechosos de neumonía covid 19.